Tomografía computada de tórax
Hallazgos: Tráquea y bronquios principales permeables, de calibre normal. Extensas opacidades en vidrio esmerilado bilateral de localización periférica y algunas peribroncovasculares en todos los lóbulos pulmonares. Existen también algunos pequeños focos de relleno y condensaciones hacia el aspecto posterior del lóbulo superior derecho e inferior izquierdo. Algunas bandas parenquimatosas subpleurales en ambas bases, mayores a izquierda. Superficies pleurales y pericardio sin alteraciones. Corazón de tamaño normal. Calcificaciones en vasos coronarios. Tronco de la arteria pulmonar de calibre conservado, mide 28 mm. Aorta torácica de calibre normal. Linfonodos mediastínicos menores de 10 mm. Esqueleto torácico sin lesiones infiltrativas ni traumáticas evidentes. Tornillo de anclaje en cabeza humeral derecha. Aumento difuso del tamaño de la glándula tiroides.
Impresión: Hallazgos altamente sugerentes de Neumonía Covid 19. Enfermedad ateromatosa de vasos coronarios. Bocio.